TOMOGRAFÍA COMPUTADA DE TÓRAX

HALLAZGOS:
Artefacto por movimiento respiratorio, que degrada la calidad de imagen. Vía aérea principal permeable. Engrosamiento de paredes bronquiales en lóbulos inferiores. Atelectasia parcial del lóbulo inferior derecho. Algunas opacidades en vidrio esmerilado peribroncovasculares mal definidas bibasales a inespecíficas, pudieran ser de origen artefactual. No se identifica nódulos pulmonares sospechosos. No se observa derrame pleural. Superficies pleurales lisas. Grandes vasos mediastínicos permeables y de calibre conservado. Placas de ateroma parcialmente calcificadas parietales aórticas. Corazón de tamaño normal. No se observa derrame pericárdico. Linfonodos mediastínicos de tamaño normal. Pequeño linfonodos hiliares derechos hasta 7 mm. Hernia hiatal por deslizamiento, con ascenso de fondo gástrico al tórax. El esófago presenta discreto engrosamiento parietal difuso y contenido líquido - aéreo. Esqueleto torácico sin lesiones infiltrativas. Fracturas costales bilaterales en distintos estadios de evolución. Discreta disminución de altura de la plataforma superior de cuerpos vertebrales lumbares, de aspecto degenerativo.

IMPRESIÓN:
Atelectasia parcial del lóbulo inferior derecho. Hernia hiatal ni engrosamiento parietal difuso esofágico que puede ser origen inflamatorio. Ateromatosis aórtica. Fracturas costales bilaterales.